Descripción de hallazgos: Árbol traqueo bronquial principal permeable. No se identifican focos de condensación. Nódulos sólidos de mayor tamaño respecto a estudio previo. Por ej un nódulo de 15 mm en el segmento anterior del LSI (img 79) medía 9 mm y otro de 6.5 mm a nivel del segmento lingular superior (img 80) medía 5 mm. Los otros nódulos miden 7 mm a nivel del segmento superior del LII (img 79) y de 8 mm a nivel del segmento apical del LSD (img 36),. Se ha hecho evidente nódulo de aspecto sólido, de 5 mm a nivel del segmento medial del LM (img 80). Superficies pleurales y pericardio sin alteraciones. Corazón de tamaño normal. Grandes vasos mediastínicos de calibre y trayecto normales. No se observan linfonodos mediastínicos aumentados de tamaño. Esqueleto torácico sin lesiones de aspecto agresivo.
Impresión diagnóstica: Metástasis pulmonares de mayor tamaño respecto a estudio previo.